HALLAZGOS: Adecuado contraste de arteria pulmonar y ramas principales. No se observa defecto de llene sugerente de trombos. El tronco de la arteria pulmonar es de calibre normal. Corazón de tamaño normal, con una relación VD-VI menor a 1. Extensas calcificaciones en arterias coronarias. Aorta torácica de calibre conservado con placas de ateroma calcificadas con marcada irregularidad de su superficie y disminución de calibre del lumen especialmente en aorta abdominal. Ateromatosis cálcica de los troncos supraaórticos, con disminución del calibre del lumen de la arteria subclavia izquierda. Linfonodos mediastínicos e hiliares normales. Vía aérea principal permeable. Tenues opacidades reticulares y en vidrio esmerilado en la periferia de ambos campos pulmonares, mayor hacia las bases, donde se asocia a algunas bronquiolectasias por tracción. No se observa imágenes de condensación. No se observa derrame pleural ni neumotórax.
IMPRESIÓN DIAGNÓSTICA: Examen sin evidencias de tromboembolismo pulmonar. Signos de enfermedad pulmonar intersticial con elementos de fibrosis. Extensa ateroesclerosis de aorta, arterias coronarias y troncos supraaórticos, con placas de superficie irregular en aorta descendente.